Informe de TC de tórax
Hallazgos: Examen técnicamente adecuado, con buena opacificación de la arteria pulmonar y sus ramas. Defecto de llene central, compatible con tromboembolismo pulmonar agudo que compromete las ramas del segmento apical, anterior y posterior del LSD, del lóbulo medio y segmentos lateral y posterior del LID. También existe tromboembolismo pulmonar del segmento anterior del LSI. Tronco de la arteria pulmonar de 24 mm de diámetro. Cámaras cardiacas de tamaño conservado, con relación VD/VI < 1. Grandes vasos mediastínicos de calibre normal. Escasa ateromatosis en el arco aórtico No se observan linfonodos mediastínicos aumentados de tamaño. Superficies pleurales y pericardio sin alteraciones. Árbol traqueo-bronquial principal permeable. En ventana pulmonar se observan múltiples focos de condensación asociado a vidrio esmerilado de aspecto triangular, con base en superficie pleural, sugerentes de focos de infarto pulmonar. Banda atelectásica basal bilaterales. No se observan nódulos sospechosos. Esqueleto torácico sin lesiones traumáticas ni destructuvas evidentes.
Impresión: Signos de tromboembolismo pulmonar multisegmentario sin signos de sobrecarga cardíaca. Focos de condensación triangulares con base en superficie pleural sugerentes de infartos pulmonares. Bandas atelectásicas bibasales. Escasa ateromatosis aórtica.